Tomografía computada de tórax
Hallazgos: Se logra adecuada opacificación de la arteria pulmonar la que es de calibre normal a nivel de su tronco principal. No se identifica imagenes endoluminales sugerentes de trombos Árbol tráqueo-bronquial principal permeable. Se observa un área de leve menor calibre e irregularidad del lumen de la traquea en su segmento inmediatamente distal al cartílago cricoides, probablemente en contexto post quirúrgico. Restantes segmentos traqueo bronquiales de calibre conservado. Grandes vasos mediastínicos de trayecto y calibre normal. Linfonodos mediastínicos de tamaño dentro de limites normales. Pulmones adecuadamente insuflados. Banda atelectásica basal derecha. Nódulo de 4mm en el segmento inferior del lóbulo superior derecho. Aumento de volumen de tejido adiposo mediastínico, compatible con lipomatosis. No se observa derrame pleural. Corazón de tamaño normal. Leve engrosamiento focal pericardico anterior al tracto de salida del VD.
Impresión diagnóstica: Examen negativo para tromboembolismo pulmonar. Nódulo pulmonar de origen indeterminado a derecha. Leve estenosis traqueal según lo descrito, probablemente post quirúrgico.